Informe de TC de tórax
Descripción de hallazgos: Árbol traqueo-bronquial principal permeable. Con leve engrosamiento bronquial difuso. Pulmones con opacidades pulmonares de vidrio esmerilado bilaterales, parcheadas y periféricas que comprometen todo los lóbulos pulmonares con de mayor compromiso de los lóbulos superiores, con algunos pequeños lobulillos de respeto donde identifican signos del atolón. Pequeñas condensaciones parcheadas y atelectasias bibasales en ambos lóbulos inferiores. Bronquiectasias de tracción en ambos lóbulos inferiores. Nódulo pulmonar sólido de aproximadamente 1 cm de diámetro, espiculado, en el segmento apical del lóbulo superior derecho, que podría ser secuela. Leve enfisema paraseptal apical derecho. Identifican algunos quistes pulmonares. El más grande de ellos en el segmento todo medial del lóbulo inferior derecho de aproximadamente 2 cm de diámetro. No se identifica derrame pleural. Calcificación pleural derecha de aproximadamente 8 mm de diámetro. Pericardio sin alteraciones. Corazón de tamaño normal. Grandes vasos mediastínicos de trayecto y calibre normales. Ateromatosis calcificada aorto-coronaria. Linfonodos subcarinal de 10 mm de diámetro y paratraqueales derechos prominentes. Esqueleto torácico sin lesiones traumáticas ni infiltrativas evidentes.
Impresión: Los hallazgos descritos son altamente sugerentes de neumonía multifocal por COVID-19. Nódulo pulmonar sólido en el lóbulo superior derecho. Leve enfisema paraseptal. Adenopatía subcarinal. Ateromatosis calcificada aorto-coronaria difusa. Leve bronquiectasias por tracción en ambos lóbulos inferiores.